Hallazgos: Aorta torácica de calibre conservado en todos sus segmentos, alcanza un diámetro máximo de 39 mm en aorta ascendente. Presenta mínima cantidad placas calcificadas en segmento torácico ascendente y leve en arco, aorta descendente y en porción sinusal. Troncos supraaórticos de calibre conservado, con leve cantidad de placas calcificadas en sus orígenes. Origen común del tronco arterioso braquiocefálico y de la AC común izquierda. Pericardio sin alteraciones. Distancia mínima del borde posterior del esternón a la pared del ventrículo derecho de 13 mm. Corazón de tamaño normal. Extensas calcificaciones en el plano valvular aórtico y en vasos coronarios. No se observa derrame pleural. Vía aérea central permeable. Parénquima pulmonar sin imágenes de condensación. Bandas parenquimatosas paravertebrales asociadas a bronquiolectasias en lóbulo inferior derecho. Nódulo pulmonar de 6 mm en língula (imagen 50). No se observan otros nódulos pulmonares mayores de 6 mm. Pequeños granulomas calcificados bilaterales. No se identifican adenopatías mediastínicas. Esqueleto torácico sin lesiones de aspecto destructivo evidentes.
Impresión: Esclerosis cálcica valvular aórtica. Enfermedad ateromatosa de vasos coronarios. Ateromatosis aórtica, con mínima cantidad placas en aorta ascendente. Pequeño nódulo pulmonar izquierdo, indeterminado.